TC de tórax

Hallazgos:
Árbol traqueo-bronquial principal permeable. Corazón de tamaño normal. No se observa derrame pericárdico. Grandes vasos mediastínicos de trayecto y calibre normales. No se observan linfonodos mediastínicos aumentados de tamaño. Pulmones de adecuada transparencia, sin imágenes de condensación. No se observa derrame pleural. Fractura por aplastamiento del cuerpo vertebral de L1.

Impresión diagnóstica:
Fractura por aplastamiento del cuerpo vertebral de L1.